TC de tórax

Descripción de hallazgos:
Árbol tráqueo-bronquial principal permeable. Grandes vasos mediastínicos de trayecto y calibre normal. Pulmones bien insuflados, sin imágenes de condensación. Nódulo sólido, de 5 mm, en segmento superior del LID. No se observa derrame pleural. No se observa linfonodos mediastínicos aumentados de tamaño. Corazón de tamaño normal. Nódulos tiroideos izquierdos menores de 10 mm

Impresión diagnóstica:
Nódulo en el lóbulo inferior derecho de naturaleza indeterminada.